TC de tórax
Hallazgos: Árbol traqueo-bronquial principal permeable. No se observa imágenes de condensación. Nódulos calcificados benignos en el segmento apical del lóbulo superior derecho. Nódulo sólido paracisural derecho de 4 mm y de morfología triangular (Imagen 161), que no ha variado de tamaño. No han aparecido nuevos nódulos pulmonares. Superficie pleural y pericardio sin alteraciones. Pequeña calcificación en cúpula del hemidiafragma derecho, sin cambios. Corazón de tamaño normal. Grandes vasos mediastínicos de calibre y trayecto normales. No se observa linfonodos mediastínicos ni axilares aumentados de tamaño. Esqueleto torácico sin lesiones traumáticas ni infiltrativas evidentes.
Impresión: Control de nódulos pulmonares, sin cambios con respecto a estudio del 2015.